Tomografía computada de tórax
Hallazgos: Árbol tráqueo-bronquial principal permeable, con tubo endotraqueal cuyo extremo distal se encuentra a aproximadamente 1 cm de la carina. Catéter yugular interno derecho con extremo distal en la vena innominada ipsilateral. Grandes vasos mediastínicos de trayecto y calibre normal. Derrame pleural derecho severo, derrame de leve cuantía a izquierda , sin evidencia de tabiques ni realce pleural. Atelectasia del campo pulmonar derecho (salvo el LM) , con broncograma aereo, y de los segmentos basales posteriores del lóbulo inferior a izquierda. Adenopatía de la grasa epipericárdica de 7 mm. Corazón de tamaño normal. Sonda esofágica con extremo distal en estómago.
Impresión diagnóstica: Derrame pleural severo a derecha y leve a izquierda asociado a atelectasias pasivas bilaterales. Extensa atelectasia del campo pulmonar derecho. Adenopatía paracardiaca.